Informe de TC de tórax

Descripción de hallazgos:
Árbol traqueo-bronquial principal permeable. Cánula de traqueostomía bien posicionada. Persisten extensos focos de condensación bilaterales, y atelectasia de ambos lóbulos inferiores. Han aparecido nuevos focos de relleno alveolar en ambos lóbulos superiores. Derrame pleural bilateral mayor a derecha, de leve mayor extensión que en estudio previo, sin realce de las hojas pleurales. Determinar atelectasia compresiva de segmentos basales de ambos lóbulos inferiores. Ha desaparecido la pequeña colección hidroaérea del medastino anterior descrita en estudio previo. Leve enfisema paraseptal bilateral de predominio en lobulos superiores. Corazón aumentado de tamaño. Ateromatosis coronaria. Prótesis valvular mitral. No se observa derrame pericárdico Grandes vasos mediastínicos de trayecto y calibre normales. Ateromatosis aórtica. Se observa oclusión desde el origen de la arteria subclavia izquierda, con flujo desde la arteria vertebral. Puente aortocoronario desde la cara anterior de la aorta ascendente, que aparece ocluido a pocos centímetros de su origen. Puente mamario interno derecho aparece permeable. Menor extensión del defecto de llene periférico de ambas venas yugulares, descrito en estudio previo. Adenopatías mediastínicas paratraqueales bilaterales, de hasta 10 mm. Esqueleto torácico sin lesiones traumáticas ni infiltrativas evidentes. Suturas de esternotomía media. Sonda enteral con extremo distal infradiafragmático. Vía venosa central subclavia izquierda con extremo distal en vena cava superior.

Impresión diagnóstica:
Condensaciones bilaterales, opacidades nuevas en ambos lóbulos superiores. Derrame pleural bilateral, de mayor extensión que en estudio previo. Adenopatías mediastínicas, probablemente reactivas. Enfisema pulmonar. Trombosis venosa profunda yugular bilateral. Oclusión crónica de subclavia izquierda. Puente aortocoronario ocluido.